TC de tórax

Descripción de hallazgos:
Se obtiene adecuado contraste a nivel de arteria pulmonar, pero examen está técnicamente muy limitado por importante artefacto de movimiento. No se identifican defectos de llene endoluminales a nivel de arteria pulmonar, sus troncos principales y sus ramas segmentarias. La relación ventrículo derecho - ventrículo izquierdo es igual a 1. El tronco de la arteria pulmonar mide 34 mm de diámetro. Aorta torácica y troncos arteriales supraaórticos de calibres y configuración normal. Silueta cardíaca de tamaño normal, con discreto derrame pericárdico. Condensación de los segmentos basales lateral, medial y posterior del lobulo inferior derecho y total del lobulo inferior izquierdo. Imágenes de condensación peribronquial a nivel de los segmentos lingulares. Vía venosa central yugular derecha con su extremo distal en aurícula derecha. Sonda enteral que enhebra esófago torácico, con su extremo distal a nivel de estómago.

Impresión diagnóstica:
Examen sin evidencias actuales de tromboembolismo pulmonar. Condensaciones peribronquiales en los segmentos lingulares y en ambos lobulos inferiores, que pueden estar en el contexto de un cuadro infeccioso. Signos de hipertensión pulmonar. Derrame pericárdico.